Informe de TC de tórax
Descripción de hallazgos: Vía aérea central permeable, tubo traqueal posicionado adecuadamente. Drenaje quirúrgico ingresando por acceso cervical, con su extremo distal en el espacio esofágico medio. Vía venosa yugular derecha que muestra trombo burbujas de gas pericatéter. Vía venosa periférica - Central superior derecha con extremo distal en vena cava superior. La aorta ascendente tiene un diámetro de 38 mm, el tronco y arteria pulmonar 25 mm. Corazón de tamaño global levemente aumentado, con dilatación auricular. No observo derrame pericárdico. Cambios postquirúrgicos de esófago gastrectomía, con presencia de una colección líquida con componente hemático heterogénea en el lecho quirúrgico y drenaje quirúrgico epigástrico in situ. Derrame pleural de leve cuantía bilateral. Parénquima pulmonar parcialmente insuflado, presentando múltiples granulomas calcificados, atelectasia plana periférica en lóbulo superior izquierdo. Atelectasia pasiva de lóbulos inferiores.
Impresión: Cambios postquirúrgicos de esófago gastrectomía. Trombo pericatéter y algunas burbujas de gas en relación al catéter yugular derecho, lo que pudiese indicar infección de catéter. Leve derrame pleural bilateral.